Hallazgos: Árbol traqueo-bronquial principal permeable. Pulmones adecuadamente insuflados, sin imágenes de condensación ni nódulos sospechosos. Superficies pleurales y pericardio sin alteraciones. Corazón de tamaño normal. Prótesis valvular aórtica. Grandes vasos mediastínicos de trayecto y calibre normales. Catéter de quimioterapia, con extremo distal en vena cava superior. No se observan linfonodos mediastínicos aumentados de tamaño. Suturas esternales indemnes. El arco lateral de la novena costilla derecha muestra una lesión esclerotica con componente de partes blandas compatible con implante, mas evidente que en estudio previo.
Impresión: Implante costal derecho.